Informe de TC de tórax
Hallazgos: Adecuado contraste de arteria pulmonar y ramas principales. Dilatación y defectos de llene que comprometen la arteria interlobar derecha, las ramas lobares inferiores y ramas segmentarias y subsegmentarias de lóbulos superiores e inferiores compatibles con trombos. El tronco de la arteria pulmonar es de calibre normal, mide 21 mm. Corazón de tamaño conservado, con una relación VD-VI menor de uno. Aorta torácica de calibre conservado. Linfonodos mediastínicos de tamaño normal. Vía aérea principal permeable. No se observa focos de condensación. Atelectasias subsegmentarias en lóbulos inferiores. No se observa derrame pleural.
Impresión: Tromboembolismo pulmonar lobar, segmentario y subsegmentario bilateral de aspecto agudo sin signos de sobrecarga ventricular.